Tomografía computada de tórax

Descripción de hallazgos:
Tráquea y bronquios permeables, de calibre normal. Leves cambios cicatriciales apicales bilaterales. Enfisema pulmonar de predominio centrolobulillar, mayor en la regiones medias y superiores. Nódulo de 10,5 mm en el lóbulo superior derecho, lobulado, bien delimitado, con una densidad de hasta 94 UH. No se observan otros nódulos. Calcificaciones parenquimatosas residuales en el lóbulo medio. Superficies pleurales normales. Placas de calcio en la pared aórtica. Corazón de tamaño normal. No se observan linfonodos mediastínicos aumentados de tamaño. Cambios degenerativos de columna dorsal.

Impresión:
Nódulo pulmonar derecho de naturaleza indeterminada. Enfisema pulmonar.